TOMOGRAFÍA COMPUTADA DE TÓRAX
ANTECEDENTES: Sospecha de neumonía, masa en la base pulmonar izquierda.
DESCRIPCIÓN DE HALLAZGOS: Vía aérea principal permeable. Ascenso del hemidiafragma izquierdo. No se observa focos de condensación. Atelectasia segmentaria lingular. Pequeños nódulos subpleurales de 3 mm en segmentos basal anterior del lóbulo inferior derecho, medial del lóbulo medio y apicoposterior del lóbulo superior izquierdo, inespecíficos. No se observa nódulos de morfología sospechosa. Pequeño quiste aéreo de 8 mm en el lóbulo inferior derecho. Superficie pleural lisa, no se observa derrame. Grandes vasos mediastínicos permeables y de calibre normal. Corazón de tamaño normal, no se observa derrame pericárdico. No se observaron adenopatías. Esqueleto torácico sin lesiones destructivas.
IMPRESIÓN: Sin hallazgos de significado patológico.